TC de tórax

Hallazgos:
Árbol traqueo bronquial permeable, con algunas secreciones adheridas. Pulmones adecuadamente insuflados. No se observan focos de condensación. Nódulo sólido de 7 mm en segmento anterior lóbulo superior derecho, sin cambios respecto a estudio previo (imagen 106). Otro pequeño nódulo adyacente, también sin cambios. Superficies pleurales y pericardio sin alteraciones. Leve dilatación de la aorta descendente proximal de 36 mm. Ateromatosis en aorta descendente y coronarias. Corazón de tamaño normal. No se observa linfonodos mediastínicos aumentados de tamaño Pequeña hernia hiatal por deslizamiento. No se observa lesiones óseas destructivas en el esqueleto torácico.

Impresión:
Nódulo pulmonar derecho sin cambios desde 2016, de comportamiento benigno. Ateromatosis aórtica y coronaria. Pequeña hernia hiatal.